Hallazgos:
Árbol traqueo-bronquial principal permeable. Engrosamiento de las paredes bronquiales en forma difusa. Ha aparecido una masa de aspecto neoplásico subcarinal y lateralizada a derecha de 40 X 48 mm con compromiso del bronquio intermediario que determina atelectasia completa del LM y el LID. Esta lesión presenta bordes bien definidos hacia la región mediastínica y se confunde con la atelectasia descrita hacia lateral. Es homogénea sin uso de contraste y sin calcificaciones. Contacta el esófago sin un claro plano de clivaje con este. Se asocia algunas adenopatías regionales parcialmente definidas de hasta 14 mm. El parénquima atelectásico es homogéneo, sin evidentes masas en su espesor. Patrón reticular, asociado a bronquiectasias, bronquioloectasias y panalización de predominio subpleural y de lóbulos inferiores, respetando recesos costofrénicos, sin cambios significativos respecto a estudio previo. Enfisema centrolobulillar y paraseptal, acentuado hacia los segmentos apicales, de mayor cuantía que estudio previo. No observo imágenes de condensación ni nódulos mayores de 5 mm. Ya no es visible nódulo izquierdo mencionado en examen previo. Superficies pleurales y pericardio sin alteraciones. Corazón de tamaño normal. Ateromatosis aórtica. El tronco de la arteria pulmonar mide 31 mm. El resto de los ganglios mediastínicos e hiliares levemente aumentados de tamaño, descritos en examen previo, sin cambios. Esqueleto torácico sin lesiones. Cambios degenerativos de la columna dorsal. Pequeña hernia hiatal por deslizamiento.

Impresión:
Masa de aspecto neoplásico subcarinal lateralizada a derecha con signos de invasión del bronquio intermedio. Atelectasia completa del lóbulo inferior derecho y lóbulo medio. Adenopatías hiliares derechas. Enfermedad pulmonar intersticial fibrosa asociado a moderado enfisema.